Descripción de hallazgos:
Árbol traqueo-bronquial permeable. No se observan focos de condensación ni nódulos mayores de 3 mm. No se observa derrame pleural. Corazón de tamaño normal, no se identifica derrame pericárdico. Grandes vasos mediastínicos de trayecto y calibre normal. No se observan adenopatías mediastínicas ni hiliares. No se observa lesiones óseas traumáticas ni destructivas. Espondilosis dorsal.

Impresión:
Estudio sin evidencia diseminación torácica de primario conocido.